HALLAZGOS:
Examen técnicamente adecuado, con buena opacificación de la arteria pulmonar y sus ramas. No se observan defectos de llene en el árbol arterial pulmonar compatibles con trombos. Tronco de la arteria pulmonar de 32 mm de diámetro. Cámaras cardiacas de tamaño conservado, con relación VD/VI < 1. Restantes grandes vasos mediastínicos sin alteraciones. No se observan linfonodos mediastínicos aumentados de tamaño. Superficies pleurales y pericardio sin alteraciones. Árbol traqueo-bronquial principal permeable. Pulmones sin imágenes de condensación ni nódulos sospechosos. Esqueleto torácico sin lesiones traumáticas ni infiltrativas evidentes. Esteatosis hepática. Nódulo hipodenso renal izquierdo, sugerente de quiste.

IMPRESIÓN:
Examen sin evidencias de tromboembolismo pulmonar. Aumento de calibre del tronco de la arteria pulmonar, de menor magnitud respecto a examen previo, sugerente de hipertensión pulmonar.